Hallazgos: Vía aérea principal permeable. Opacidades en vidrio esmerilado bilaterales en todos los lóbulos, algunas redondeadas, de predominio basal y periférico, asociado a consolidaciones en los lóbulos inferiores. No se identifican nódulos sospechosos. No se observa derrame pleural ni pericárdico. Corazón de tamaño normal. Grandes vasos mediastínicos de calibre normal. No se observa linfonodos aumentados de tamaño. Esqueleto torácico sin lesiones traumáticas ni destructivas. Pequeña hernia hiatal. Hígado con prominencia cisural e hipertrofia relativa del caudado.
Impresión diagnóstica: Neumonía multifocal, con patrón típico de COVID-19. Pequeña hernia hiatal.